Descripción de hallazgos: Vía aérea principal permeable. No se observan focos de condensación. Opacidad nodular de 6 mm en el segmento posterior del lóbulo superior derecho, sin cambios. Nódulo de 3 mm en segmento anterior del lóbulo superior izquierdo, de 3 mm en segmento lingular superior y de 2 mm en segmento lingular inferior, estable respecto a control previo. Nódulos subpleurales y paracisurales bilaterales de hasta 4 mm, sin cambios. No se observa derrame pleural ni neumotórax. Grandes vasos mediastínicos de trayecto y calibre normales. Corazón de tamaño normal. No se observa linfonodos mediastínicos mayores a 10 mm.
Impresión diagnóstica: Control de nódulos pulmonares bilaterales, sin cambios respecto a estudio previo.